Tomografía computada de tórax
Hallazgos: Se obtuvo adecuada representación del territorio arterial pulmonar con la inyección de medio de contraste endovenoso, el tronco de la arteria pulmonar se ve dilatado hasta 3,5 cm, hay permeabilidad hasta ramas segmentarias. La relación de diámetro ventrículo derecho y ventrículo izquierdo es menor a 1. Dilatación difusa de la aorta torácica predominando en la aorta ascendente más cefálica y el arco y la aorta ascendente alcanzado un diámetro máximo de 5 cm en la unión entre la aorta ascendente y el arco. Vena cava superior permeable, hay una compresión del tronco venoso izquierdo producto de la dilatación aórtica, que determina abundante reflujo de medio de contraste a través de colaterales contrastándose incluso el segmento IV A hepático. Derrame pleural bilateral. Atelectasia pasiva de los segmentos basales de ambos lóbulos inferiores. Cardiomegalia global, no observo calcificaciones pericárdicas.
Impresión diagnóstica: Sin evidencias de trombo embolismo pulmonar actual. Moderado derrame bilateral asociado a condensación atelectásica bi basal. Dilatación de la aorta torácica. Signos de hipertensión pulmonar.